HALLAZGOS:
Árbol tráqueo-bronquial principal permeable, con tubo endotraqueal a 3.4cm de la carina. Focos de condensación comprometiendo segmentos basales de ambos lóbulos inferiores, segmento posterior del lóbulo superior derecho y segmento lingular inferior. Derrame pleural laminar bilateral. No se observa linfonodos mediastínicos aumentados de tamaño. Grandes vasos mediastínicos de trayecto y calibre normal. Corazón de tamaño normal. Línea venosa yugular derecha avanzada hasta vena cava superior. Sonda enteral avanzada por esófago.

IMPRESIÓN:
Focos de condensación en localizaciónes descritas. Derrame pleural laminar bibasal.